INFORME DE TC DE TÓRAX

HALLAZGOS:
Se obtiene contraste adecuado de la arteria pulmonar y sus ramas. Gran defecto de llene periférico comprometiendo parte del tronco de la arteria pulmonar, ambas ramas principales y arterias interlobares, insinuándose hacia algunas ramas segmentarias.. También se observa algunos defectos con aspecto de membranas en rama interlobar derecha y rama segmentaria del lobulo inferior derecho. Dilatación del tronco de la arteria pulmonar y ramas. Patrón de atenuación en mosaico en ambos pulmones. Dilatación de arterias bronquiales. Aumento de tamaño de cámaras cardiacas derechas. Relación VD/VI mayor de 2.